Tomografía computada de tórax
Descripción de hallazgos: Árbol traqueo-bronquial principal permeable. No se identifica focos de condensación ni nódulos pulmonares mayores de 5 mm. Imágenes aisladas de enfisema centrolobulillar. Superficie pleural y pericardio sin alteraciones. Corazón de tamaño normal. Grandes vasos mediastínicos de calibre y trayecto conservado. No se observa linfonodos mediastínicos aumentados de tamaño. Placas de ateroma calcificadas en la aorta torácica descendente. Esqueleto torácico sin evidencia de lesión traumática ni infiltrativa. Cálculos renales bilaterales de hasta 4 mm, no obstructivos.
Impresión: Mínimo enfisema pulmonar. Ateromatosis aórtica. Nefrolitiasis bilateral no obstructiva.